Informe de TC de tórax

Hallazgos:
Traquea y bronquios permeables y de calibre normal. No se observan focos de condensación. Banda lineal atelectásica subsegmentaria en el lóbulo medio. Grandes vasos de configuración y calibre normal. Placa de ateroma calcificada en el cayado aórtico. Corazón de tamaño normal, sin dilatación de cavidades. Engrosamiento pericárdico de contorno irregular No se observa linfonodos hiliares o mediastínicos aumentados de tamaño.

Impresión:
Examen sin evidencias de neumonia. Ateromatosis aórtica. Engrosamiento pericárdico.